TOMOGRAFÍA COMPUTADA DE TÓRAX

HALLAZGOS:
Aorta torácica de calibre y trayecto conservado en todos sus segmentos. No se identifican signos de sangrado activo, tampoco aneurismas, flap de disección ni trombo mural. Tronco de la arteria pulmonar de calibre normal, mide 23 mm de diámetro, no hay tromboembolismo central. Corazón tamaño normal. Linfonodos mediastínicos de tamaño conservado. Leve derrame pleural bilateral mayor a derecha, sin signos de encapsulamiento. Árbol traqueobronquial permeable. Atelectasias subsegmentarias pasivas en los segmentos basales posteriores bilaterales. No se identifican focos de condensación ni nódulos de aspecto sospechoso. No se identifican lesiones óseas de aspecto agresivas.

IMPRESIÓN:
Estudio sin evidencia de sangrado activo torácico. Leve derrame pleural bilateral, mayor a izquierda, atelectasia pasiva bibasal.